TOMOGRAFÍA COMPUTADA DE TÓRAX

HALLAZGOS:
Vía aérea principal permeable. Focos de condensación bilaterales de distribución predominantemente periférica y posterior, mayor en las bases, acompañados de imágenes en vidrio esmerilado y otras en halo reverso, que comprometen todos los lóbulos. Quiste aéreo de pared fina de 10 mm en el lóbulo superior derecho, inespecífico. Pequeño nódulo calcificado en el segmento basal posterior del lóbulo inferior izquierdo, benigno. No se observa neumotórax ni derrame pleural. Grandes vasos mediastínicos de calibre normal. Calcificaciones parietales aórticas y en el origen de los troncos supraaórticos. Corazón de tamaño normal. No se observa derrame pericárdico. Calcificaciones en arterias coronarias. Linfonodos prevasculares, paratraqueal inferior e hiliares derechos de hasta 11 mm. Sin lesiones óseas de carácter agresivo. Imágenes hipodensas corticales renales bilaterales, puede corresponder a quistes.

IMPRESIÓN:
Neumonía multifocal, con patrón altamente sugerente de Covid 19. Adenopatías mediastínicas e hiliares derechas. Ateromatosis aortocoronaria.